Tomografía computada de tórax

Hallazgos:
Arbol tráqueo bronquial principal permeable. La masa del lóbulo inferior izquierdo mantiene su diámetro transverso en 16 mm., y no ha variado su morfología. Persisten nódulos pulmonares bilaterales, en similar cuantía, aquel presente en el segmento lateral del lóbulo medio mide 3 mm. y en el examen previo medía 5 mm., otro nódulo del segmento superior del lóbulo inferior derecho persiste de similar tamaño (6 mm.). No han aparecido nuevos nódulos pulmonares. Persisten los signos de linfangitis carcinomatosa caracterizado por septos engrosados en los segmentos basales de ambos lóbulos inferiores. No se observa derrame pleural. En el mediastino han disminuido de tamaño las adenopatias, de modo que actualmente se ven representadas por un engrosamiento mal delimitado a nivel de ambos hilios pulmonares, mayor a izquierda, con algunas calcificaciones. Corazón de tamaño normal, no observo derrame pericárdico. Aorta y arteria pulmonar de calibre normal. Persiste múltiples lesiones esqueléticas escleróticas vertebrales, costales y en el esternón.

Impresión:
Disminución de tamaño de las adenopatías mediastínicas y de uno de los nódulos pulmonares subcentimétricos, resto de las lesiones, incluyendo la masa primaria, permanecen estables.